Tomografía computada de tórax

Hallazgos:
Examen limitado por artefacto de movimiento. Paciente traqueostomizado, con extremo distal de cánula, que contacta y deprime la pared posterior de la tráquea. Árbol traqueo-bronquial principal permeable, con secreción mucosa a nivel de la tráquea y engrosamiento bronquial bilateral. Opacidades peribronquiales de relleno alveolar en el lóbulo superior derecho. Numerosos micronódulos pulmonares bilaterales que impresionan centrolobulillares, algunos peribronquiales y otros periféricos. Nódulo de 10 mm en el lóbulo superior derecho (imagen 115). Superficies pleurales y pericardio sin alteraciones. Corazón de tamaño normal. Calcificaciones en la válvula aórtica. Grandes vasos de calibre y trayecto normal. Ateromatosis aórtica y de vasos supraaórticos. No observo linfonodos mediastínicos mayores a 10 mm. Esqueleto torácico sin lesiones traumáticas ni destructivas. Espondilosis dorsal multisegmentaria. Sonda de alimentación con extremo distal en estómago.

Impresión diagnóstica:
Pequeño foco de condensación en el lóbulo superior derecho y signos de bronquiolitis infecciosa. Nódulo pulmonar superior derecho inespecífico. Aterosclerosis aórtica.